TC de tórax
Descripción de hallazgos: Vía aérea principal permeable. Bronquiectasias cilíndricas bilaterales, de predominio basal y a derecha. No se observa focos de condensación. Mínimo retículo y septos engrosados subpleurales en la base derecha, asociados a aisladas bronquiolectasias por tracción. No se observa panal. Enfisema pulmonar paraseptal sustancial, con mínimo esmerilado adyacente a las áreas de enfisema de mayor tamaño, en la língula y segmentosuperior del lóbulo inferior derecho. Nodulillos centrolobulillares en el segmento lateral del lóbulo medio, con pequeños focos de relleno alveolar periféricos. Nódulos sólidos de 4 mm en segmento lateral del lóbulo medio, de 3 mm en el segmento anterior del lóbulo superior derecho y de 5 mm en el segmento basal anterior del lóbulo inferior derecho, no han variado respecto a estudio previo, lo que en corresponde a un comportamiento benigno. No se observa derrame pleural. La aorta ascendente mide 39 mm. Calcificaciones parietales aórticas. Corazón de tamaño conservado. Calcificaciones coronarias. No se observa derrame pericárdico. Stent en arteria circunfleja. Tampoco se observan adenopatías. Sonda enteral avanzada a abdomen. Sin lesiones óseas de carácter agresivo.
Impresión: Signos de bronquiolitis infecciosa del lóbulo medio. Bronquiectasias bilaterales. Enfisema pulmonar y mínimos cambios fibróticos pulmonares derechos. Ateromatosis aortocoronaria.